Tomografía computada de tórax
Hallazgos: Traquea y bronquios principales permeables. Pulmones bien insuflados. En el lóbulo superior derecho se observan dos pequeños nódulos de 3 mm de diámetro. En el segmento anterior del lóbulo inferior derecho se visualiza un nódulo de 2 mm. No se observan focos de condensación ni signos de enfermedad intersticial. Grandes vasos de configuración y calibre conservado. Corazón de tamaño normal. Linfonodos mediastínicos de tamaño y estructura conservada. No se observan adenopatías supraclaviculares ni axilares. Nódulo de 2.3 cm de diámetro caudal a la glándula tiroides y contactando con la pared traqueal.
Impresión diagnóstica: Pequeños nódulos pulmonares de aspecto tomográfico indeterminado. Nódulo cervical.